TOMOGRAFÍA COMPUTADA DE TÓRAX
HALLAZGOS: Tubo endotraqueal a 47 mm de la carina, bien posicionado. Catéter venoso subclavio derecho con extremo distal en aurícula derecha y catéter yugular izquierdo, con extremo distal en vena cava superior. Sonda enteral, con extremo distal en estómago. Árbol traqueo-bronquial principal permeable. Con escasa secreción a nivel traqueal. Persiste foco de relleno alveolar periférico en el segmento anterior del lóbulo superior derecho y vidrio esmerilado peribroncovascular, sin cambios. Atelectasias pasivas bibasales, asociadas a leve derrame pleural bilateral, de mayor cuantía que en examen previo. Se ha hecho evidente, en este estudio no angiográfico, un defecto de llene central segmentario para los segmentos basales del LID. Corazón y grandes vasos mediastínicos, sin cambios. No se observan linfonodos mediastínicos aumentados de tamaño.
IMPRESIÓN DIAGNÓSTICA: Foco de relleno alveolar y vidrio esmerilado en LSD, sin cambios. Leve derrame pleural bilateral, de mayor cuantía respecto a examen previo. Hallazgos compatibles con tromboembolismo pulmonar segmentario del LID, de aspecto reciente.